Descripción de hallazgos:
Examen técnicamente adecuado, con buena opacificación de la arteria pulmonar y sus ramas. No se observa defectos de llene en el árbol arterial pulmonar que sugieran trombos. Tronco de la arteria pulmonar de 23 mm de diámetro. Corazón aumentado de tamaño principalmente a expensas de las cavidades izquierdas y con relación VD/VI < 1. Aorta de calibre normal, algo elongada y con calcificaciones parietales. No se observa linfonodos mediastínicos aumentados de tamaño. Derrame pleural bilateral, de leve a izquierda y de moderada cuantía a derecha. Pericardio sin alteraciones. Árbol traqueo-bronquial principal permeable. Pulmones sin imágenes de condensación ni nódulos mayores de 5 mm. De TBC basilar en vidrio mide lado peribroncovasculares en el segmento apicoposterior del lóbulo superior izquierdo. Atelectasias bilaterales de los segmentos basales posteriores, de mayor magnitud a derecha. Esqueleto torácico sin lesiones infiltrativas evidentes. Fractura por insuficiencia de la plataforma superior de D12. Esternotomía con alambres alineados continuos. Secuelas de fractura consolidadas del octavo y noveno arcos costales anteriores derechos. Dispositivo marcapasos pectoral derecho con electrodos ubicados en aurícula y ventrículo derechos.

Impresión diagnóstica:
Examen sin evidencias de tromboembolismo pulmonar. Derrame pleural bilateral, leve a izquierda y moderada cuantía a derecha. Tenues opacidades en vidrio esmerilado a izquierda, que pueden tener un origen inflamatorio-infeccioso. Atelectasias de segmentos basales posteriores bilaterales mayor a derecha. Ateromatosis aórtica. Fractura cuerpo vertebral D12 y fracturas consolidadas costales anteriores derechas.